Tomografía computada de tórax
Hallazgos: Árbol traqueo-bronquial principal permeable, con presencia de algunas imágenes endoluminales sugerentes de secreciones. Ascenso del hemidiafragma izquierdo, no visualizado en examen previo. Enfermedad pulmonar difusa con elementos de atrapamiento aéreo y fibrosis caracterizados por reticulo intralobulillar, áreas parcheadas en vidrio esmerilado con patrón en mosaico, que han aumentado levemente respecto a examen previo, bronquiectasias y bronquiolectasias por tracción; la distribución en el eje axial es periférica y en el eje craneocaudal presenta patrón predominante hacia los lóbulos inferiores y medio. Presencia de algunos nodulos centrolobulillares mal definidos, principalmente en lóbulos superiores. Atelectasias subsegmentarias basales derechas. Nódulos calcificados, uno en el segmento apicoposterior del LSI de 6 mm. y otro de 8.3 mm en el segmento posterior del LSD, ambos benignos. Engrosamiento pleural apical bilateral sin cambios. Pericardio sin alteraciones. Corazón de tamaño normal. Grandes vasos mediastínicos de trayecto y calibre normales. El tronco de la arteria pulmonar mide 28 mm, la raíz de la Aorta mide 37 mm. Ateromatosis calcificada en arco Aórtico y vasos supraaórtico. No se observan linfonodos mediastínicos aumentados de tamaño. Esqueleto torácico sin lesiones. Granuloma calcificado 7 mm en el segmento VII del lóbulo hepático derecho. Hernia hiatal. Cálculo calcificado en vesicula bilar de 3.8 mm.
Impresión: Enfermedad pulmonar difusa con elementos de fibrosis y áreas de atrapamiento aéreo que pueden estar en el contexto de neumonía por hipersensibilidad en etapa crónica con elementos de reagudización. Ascenso del hemidiafragma izquierdo, que plantea dentro de los diagnósticos diferencial parálisis diafragmática. Ateromatosis aórtica Colelitiasis Hernia hiatal